Descripción de hallazgos:
Tráquea y bronquios principales permeables y de calibre conservado. Moderado ascenso del hemidiafragma izquierdo de contorno liso con aspecto de una parálisis diafragmática. Disminución de volumen y condensación de aspecto atelectásico de parte de los segmentos basales del lóbulo inferior izquierdo y segmento lingular inferior. No se observan nódulos pulmonares. Superficies pleurales normales. Grandes vasos de configuración y calibre conservado. Leve aumento de densidad del mediastino anterior con aspecto de cambios post quirúrgicos. En la región alta izquierda se observan dos pequeños clips quirúrgicos. Corazón de tamaño normal. No se observan linfonodos hiliares o mediastínicos aumentados de tamaño.

Impresión:
Parálisis diafragmática izquierda. Atelectasia parcial del lóbulo inferior izquierdo y segmento lingular inferior. Cambios post quirúrgicos en el mediastino anterior.